TC DE TÓRAX
HALLAZGOS: Árbol tráqueo-bronquial principal permeable. Engrosamiento de paredes bronquiales. Bronquiectasias en lóbulo medio y en ambos lóbulos superiores asociadas a cambios cicatriciales y disminución de volumen, lo anterior asociado a impactaciones mucosas distales Atelectasia cicatricial del lóbulo inferior izquierdo, con bronquiectasias con nivel líquido en su interior. Se han agregado algunas opacidades de relleno alveolar en lóbulo superior derecho y medio, respecto a estudio previo. Patrón de atenuación en mosaico bilateral, sin cambios respecto a estudio previo. No se identifican nódulos mayores de 4 mm. Superficie pleural y pericardio sin alteraciones. Corazón aumentado de tamaño por crecimiento de cavidades derechas. Tronco de la arteria pulmonar dilatado, mide hasta 49 mm. Ateromatosis cálcica aórtica. No se identifica linfonodos mediastínicos aumentados de tamaño. Esqueleto óseo torácico sin lesiones traumáticas ni infiltrativas evidentes.
IMPRESIÓN: Bronquiectasias bilaterales con signos de sobreinfección. Pequeños focos de condensación neumónicos. Signos de bronquiolitis constrictiva. Atelectasia cicatricial del lóbulo inferior izquierdo. Hipertensión pulmonar.